TC de tórax
Descripción de hallazgos: Vía aérea principal permeable. Leve dilatación bronquial cilíndrica bibasal. Los nódulos sólidos pulmonares que se controlan estables en número, pero han aumentado 1-2 mm de tamaño. No se observa focos de condensación. Atelectasias bibasales. Pequeños nódulos hipodensos tiroideos. Grandes vasos mediastínicos permeables. Calcificaciones aórticas y en troncos supraaórticos. Reservorio de quimioterapia subcutáneo en pared torácica anterior derecha, con extremo de catéter en vena cava superior. Menor calibre de lo habitual de la vena braquiocefálica derecha, posiblemente secuela de trombosis. Corazón de tamaño normal. Calcificaciones coronarias, no se observa derrame pericárdico. Linfonodos hiliares y mediastínicos menores de 10 mm y sin cambios. Sin lesiones óseas de carácter agresivo.
Impresión: Leve aumento de tamaño de los nódulos pulmonares que se controlan. Resto del examen sin cambios.